TOMOGRAFÍA COMPUTADA DE TÓRAX

DESCRIPCIÓN DE HALLAZGOS:
Árbol traqueobronquial principal permeable. No se observan focos de condensación ni nódulos pulmonares de aspecto sospechoso. Pequeño quiste aéreo de pared imperceptible en lóbulo inferior izquierdo de 7 mm, inespecífico. Pleura y pericardio sin alteraciones. Grandes vasos mediastínicos de calibre y trayecto normal. Corazón de tamaño normal. No se observan linfonodos mediastínicos aumentados de tamaño. Pequeño linfonodo axilar derecho algo prominente, con diámetro axial de 11 x 17mm, pero que conserva su hilio graso habitual. No se identican lesiones óseas de aspecto agresivo. Algunos cambios degenerativos de columna dorsal. Hernia hiatal.

IMPRESIÓN DIAGNÓSTICA:
Hernia hiatal.